TC DE TÓRAX

HALLAZGOS:
Arbol traqueo bronquial principal permeable. Nódulo sólido pulmonar 5 mm ubicado en segmento basal anterior derecho No se evidencias focos de condensacion . Superficies pleurales y pericárdicas sin alteraciones. No hay derrame pleural. Corazón de tamaño normal. Grandes vasos mediastínicos son de calibre y tamaño conservados. Aorta ascendente mide 24 mm., la aorta descendente 19 mm y el tronco arteria pulmonar de 25 mm. Linfonodos en el mediastino anterior,los cuales captan avidamente el medio de contraste, estos miden 6 y 7 mm. No se identifican otros linfonodos mediastínicos mayores a 10 mm. Esqueleto óseo sin alteraciones

IMPRESIÓN:
Pequeño nodulo pulmonar de naturaleza indeterminada. Dos linfonodos en mediastino anterior hipercaptantes ,que pueden corresponder a compromiso secundario.